Hallazgos:
Se logra adecuado contraste a nivel de arteria pulmonar y sus ramas segmentarias. No se identifican defectos de llene endoluminales compatibles con trombos. Arteria pulmonar de calibre normal, mide hasta 24 mm de diámetro máximo. La relación ventrículo derecho - ventrículo izquierdo es menor a 1 y no se observa desviación del tabique interventricular hacia la izquierda. Aorta torácica y troncos arteriales supra aorticos de calibre normales y permeables. Con algunas calcificaciones ateromatosas parietales en el arco aórtico. Corazón de tamaño normal, sin derrame pericardico. Árbol tráqueo-bronquial principal de calibre normal y permeable. Pulmones bien insuflados, sin condensación. No hay derrame pleural ni neumotórax. No se observa linfonodos mediastínicos mayores a 10 mm. Prótesis valvular aórtica. Suturas esternales continuas.

Impresión diagnóstica:
Examen negativo para tromboembolismo pulmonar actual. Prótesis valvular aórtica.